Hallazgos:
Vía aérea principal permeable. Las opacidades en vidrio esmerilado han disminuido significativamente en extensión y densidad, así como se han resuelto de manera casi completa los focos de condensación. No han aparecido nuevos focos. No se observa derrame pleural. Cisura accesoria en el lóbulo inferior derecho, como variante anatómica. Los nódulos de 6 mm en el segmento lateral del lóbulo medio, en la língula y segmento basal lateral izquierdo no muestran cambios. Nódulos calcificados bilaterales, benignos. Corazón de tamaño normal. Mínimo derrame pericárdico, de menor cuantía. Grandes vasos mediastínicos de calibre y trayecto normal. No se identifica adenopatías mediastínicas. Calcificaciones puntiformes en la mama izquierda. Esqueleto torácico sin lesiones agresivas. Leve extensión intratorácica del lóbulo tiroideo izquierdo.

Impresión diagnóstica:
Regresión significa de las opacidades en vidrio esmerilado y focos de condensación que se controlan. Resto del estudio sin cambios significativos que consignar.